Informe de TC de tórax

Hallazgos:
Árbol traqueo bronquial principal permeable. Pequeñas pasiva de retráctil es de aspecto residual apical derecho. Atelectasias subsegmentarias bibasales y atelectasia parcial del lóbulo inferior izquierdo. Engrosamientos pleurales apicales bilaterales, de aspecto residual. Bronquiectasias cilíndricas en lóbulo superior izquierdo. Se ha retirado el tubo de drenaje pleural izquierdo Ha disminuido el derrame pleural derecho con componente intracisural y ha aparecido leve derrame pleural izquierdo, con atenuación de líquido, No han aparecido nódulos pulmonares de aspecto sospechoso. Corazón de tamaño conservado. Pericardio sin alteraciones. Grandes vasos mediastínicos de trayecto y calibre conservado. Ateromatosis cálcica aortica y de vasos coronarios. No se observan linfonodos mediastínicos mayores a 10 mm. No se identifica lesiones óseas traumáticas ni destructivas. Edema de partes blandas de la pared torácica. Ascenso del hemidiafragma izquierdo.

Impresión diagnóstica:
Disminución del derrame pleural derecho y aparición de leve derrame pleural izquierdo. Atelectasia parcial del lóbulo inferior izquierdo. Ateromatosis aórtica y coronaria.